Informe de TC de tórax
Hallazgos: Examen técnicamente adecuado, con buena opacificación de la arteria pulmonar y sus ramas. No se observan defectos de llene en el árbol arterial pulmonar compatibles con trombos. Tronco de la arteria pulmonar de 26 mm de diámetro. Cámaras cardiacas de tamaño conservado, con relación VD/VI dentro de lo normal. Grandes vasos mediastínicos sin alteraciones. Adenopatía paratraqueal inferior derecha de 10 mm en el eje corto. No otros se observan linfonodos mediastínicos aumentados de tamaño. Leve derrame pleural derecho, no complicado. Pericardio sin alteraciones. Aumento de volumen de la grasa extrapleural basal izquierda, de 8 x 30 mm. Tráquea y bronquios principales permeables. Engrosamiento nodular de la pared anterolateral derecha la tráquea a nivel de T5, de hasta 2 mm, sin determinar estenosis. Condensación subsegmentaria del segmento medial del lóbulo medio. En el segmento basal posterior del lóbulo inferior derecho se observa una opacidad focal en vidrio esmerilado, con áreas de condensación en su espesor, asociado a leve engrosamiento bronquial de los segmentos basales inferiores. Nódulo sólido de 11 mm en el segmento apical del lóbulo superior izquierdo (imagen 102). Atelectasias subsegmentarias del lóbulo inferior izquierdo, lóbulo medio y língula. Esqueleto torácico sin lesiones.
Impresión diagnóstica: Examen sin evidencias de tromboembolismo pulmonar. Foco de condensación del lóbulo medio de opacidad en vidrio esmerilado focal basal derecha Atelectasias subsegmentarias del lóbulo inferior izquierdo, lóbulo medio y língula Nódulo pulmonar sólido izquierdo. Derrame pleural leve a derecha. Adenopatía paratraqueal baja, inespecífica. Engrosamiento nodular de la pared la tráquea, que puede corresponder a impactación mucosa.